Tomografía computada de tórax
Hallazgos: Tráquea y bronquios fuentes permeables. Tubo traqueal insinuado al bronquio fuente izquierdo. Pequeña área de relleno alveolar basal derecha. Derrame pleural leve bilateral, con contornos algo convexos a derecha. No se observa neumotórax. Aorta torácica de calibre conservado. El tronco de la arteria pulmonar mide hasta 30 mm. Corazón de tamaño normal. Leve cantidad de líquido pericárdico. Linfonodos mediastínicos de tamaño normal, algunos de ellos calcificados. Catéter central derecho con extremo en vena cava superior. Sonda enteral con extremo infradiafragmático. Hernia hiatal por deslizamiento con ascenso del fondo gástrico al tórax. Fracturas costales derechas de aspecto antiguo.
Impresión: Leve derrame pleural bilateral, con algunos signos de tabicación a derecha. Intubación baja con tubo insinuado al bronquio fuente izquierdo. Hernia hiatal por deslizamiento.